TC de tórax

Descripción de hallazgos:
Uno de los nódulos del lóbulo superior derecho ha disminuido de tamaño y ha cambiado de forma, actualmente mide 6 mm y presenta morfología alargada, con una pequeña imagen aérea central. El otro nódulo me parece algo más tenue, pero no ha cambiado de tamaño. Han aparecido otros nódulos pulmonares, uno de ellos se ubica en el segmento lateral del lóbulo medio, mide 4 mm, dos son visibles en el segmento ápico posterior del lóbulo superior izquierdo, ambos de 3 mm, y un pequeño nódulo de 2 mm en la língula. En el segmento apical del lóbulo superior derecho se aprecia un nódulo de 5 mm. No se observan focos de condensación. En las regiones inferiores se observan signos de una leve enfermedad pulmonar intersticial, caracterizado por opacidades reticulares de predominio periférico. Superficies pleurales normales. Grandes de configuración y calibre conservado. Corazón de tamaño normal. No se observa linfonodos hiliares o mediastínicos aumentados de tamaño. Catéter de quimioterapia con extremo en vena cava superior.

Impresión diagnóstica:
Control de neoplasia testicular operada. Disminución de tamaño de uno de los nódulos visibles en estudio previo. Aparición de nódulos en el parénquima pulmonar que no estaban presentes en estudio previo. Signos de leve enfermedad pulmonar intersticial basal.